Tomografía computada de tórax
Hallazgos: Artefacto de movimiento respiratorio, lo que degrada la calidad de la imagen. Vía aérea principal permeable. Traqueostomía aparentemente bien situada con tubo con extremo a 5 cm de la carina. Respecto a examen previo, persisten algunos focos de relleno alveolar en el lóbulo superior derecho y los lóbulos inferiores que han disminuido significativamente de tamaño. Opacidades en vidrio esmerilado y reticulares bilaterales, de predominio periférico, ya visibles en estudio anterior. Derrame pleural laminar a izquierda y leve a derecha, de significativa menor cuantía. Ha aparecido moderado neumotórax derecho. Tubo pleural derecho ingresando por el flanco derecho con trayecto transabdominal y con extremo en el vértice del espacio pleural ipsilateral. Grandes vasos mediastínicos de calibre conservado, con algunas placas de ateroma parietales aórticas. Corazón de tamaño normal. Linfonodos mediastínicos de tamaño normal. Dos sondas enterales con extremo infradiagmático. Catéter venoso yugular derecho con extremo insinuado en vena cava superior. Fracturas costales derechas levemente desplazadas. Aplastamiento del octavo cuerpo vertebral dorsal. Aumento de volumen y engrosamiento de la cápsula articular glenohumeral derecha, con algunas calcificaciones, de leve menor tamaño que en examen anterior. Líquido libre perihepático.
Impresión diagnóstica: Disminución de los focos de relleno alveolar y vidrio esmerilado al comparar con estudio previo. Hidroneumotórax derecho leve, con tubo pleural con trayecto transabdominal. Derrame pleural laminar izquierdo. Signos de enfermedad pulmonar difusa con elemento de fibrosis. Sinovitis glenohumeral derecha. Ateromatosis cálcica aórtica.